HALLAZGOS:
Vía aérea principal permeable. No se observa focos de condensación. Atelectasias en banda en los lóbulos inferiores. Leve derrame pleural derecho. Dilatación de la arteria pulmonar, mide 42 mm. Aorta torácica permeable y de calibre normal, con calcificaciones parietales, así como en los troncos supraaórticos. Corazón aumentado de tamaño, con dilatación de las cámaras derechas y de la aurícula izquierda. Calcificación del anillo mitral. Extensas calcificaciones en arterias coronarias. Leve derrame pericárdico. Hernia hiatal por deslizamiento. No se identificaron adenopatías. Tiroides aumentada de tamaño, especialmente el lóbulo derecho, con algunos nódulos, lo que determina impronta y desplazamiento de la pared lateral derecha de la tráquea. Menor calibre de las venas yugular interna y braquiocefálica a derecha asociado a importante circulación colateral venosa en la pared torácica y en mediastino superior. Sin lesiones óseas de carácter agresivo. Imagen densa en cabeza humeral derecha. Lesión focal hipodensa de 17 mm en el segmento hepático II, de aspecto quístico.

IMPRESIÓN:
Signos de hipertensión pulmonar. Leve derrame pleural derecho y leve derrame pericárdico. Bocio nodular. Secuelas de trombosis yugular interna y braquiocefálica derechas.